TC DE TÓRAX
DESCRIPCIÓN DE HALLAZGOS: Árbol tráqueo-bronquial principal permeable. Campos pulmonares sin imágenes de condensación. Pequeños nódulos menores de 3mm, dos en el segmento anterior del lóbulo superior derecho, dos en el segmento anterior del lóbulo superior izquierdo de naturaleza indeterminada y uno en el segmento lateral del lóbulo inferior completamente calcificado. Opacidades reticulares subpleurales y micronódulos centro lobulillares mal definidos en ambos lóbulos superiores y algo menor en el apicoposterior izquierdo, así como también en el segmento superior del LID. Mínimo enfisema subpleural en segmento posterior del LID. Bandas atelectásicas bi basales. No se observa linfonodos mediastínicos aumentados de tamaño. Grandes vasos mediastínicos de trayecto y calibre normal. Ateromatosis cálcica aortica, de vasos supra aórticos y coronarias. No se observa derrame pleural ni derrame pericárdico. Corazón de tamaño normal. Espondilosis dorsal.
IMPRESIÓN DIAGNÓSTICA: Pequeños nódulos pulmonares de naturaleza indeterminada. Escasos elementos de fibrosis cortical en los lóbulos superiores, considerar dentro de los diagnósticos diferenciales fibroelastosis pleuropulmonar. Ateromatosis aórtica y coronaria. Espondilosis dorsal.